Informe de TC de tórax
Descripción de hallazgos: Árbol traqueo-bronquial principal permeable, con tubo traqueal con extremo distal en bronquio fuente izquierdo. Examen técnicamente adecuado, con buena opacificación de la arteria pulmonar y sus ramas. No se observan defectos de llene en el árbol arterial pulmonar compatibles con trombos. Tronco de la arteria pulmonar de 24 mm de diámetro. Leve dilatación de la aurícula izquierda. El resto de las cámaras cardiacas de tamaño conservado, con relación VD/VI < 1. Finas calcificaciones en el plano valvular aórtico. Grandes vasos mediastínicos de calibre y trayecto normales. Ateromatosis mixta del arco aórtico y aorta descendente. También se identifican placas mixtas en el tronco arterial braquiocefálico derecho y en arteria subclavia izquierda. No se observan linfonodos mediastínicos mayores de 10mm. Derrame pleural moderado derecho y leve izquierdo de densidad líquida, asociado a atelectasia casi total del lóbulo inferior derecho y subsegmentarias del lóbulo inferior izquierdo. Pulmones sin imágenes de condensación ni nódulos pulmonares sospechosos. Esqueleto torácico sin lesiones infiltrativas evidentes. Sonda de alimentación avanzada a fondo gástrico.
Impresión: Examen sin evidencias de tromboembolismo pulmonar. Intubación monobronquial izquierda, se avisa hallazgo a médico en sala. Moderado derrame pleural derecho y leve izquierdo, con atelectasia parcial del lóbulo inferior derecho y subsegmentarias basales izquierdas. Ateromatosis aórtica y de vasos supraaórticos.